TOMOGRAFÍA COMPUTADA DE TÓRAX
HALLAZGOS: La vía aérea central es tortuosa, permeable sin lesiones endoluminales. Hay abundante bronquiectasias cilíndricas en el lóbulo medio de la língula y segmento superior del lóbulo inferior derecho. Atelectasia cicatricial asociado a bronquiectasias quísticas del lóbulo superior derecho. Hay abundantes imágenes de impactación mucosa bronquiolar. La alteración del parénquima pulmonar es inhomogénea con áreas extensión de menor atenuación y menor densidad vascular. No hay derrame pleural ni pericárdico. Hay deformidad de varios arcos costales a derecha. Las imágenes del abdomen superior muestran una lesión periférica calcificada del hígado ovalada. En ubicación para traqueal y subcarinal se observa ganglios aumentados de tamaño de hasta 8 mm.
IMPRESIÓN DIAGNÓSTICA: Extensa alteración de la vía aérea, con bronquiectasias, imágenes de impactación mucosa y signos de atrapamiento aéreo. Atelectasia cicatricial del lóbulo superior derecho probablemente secundario a enfermedad granulomatosa antigua. Ateromatosis cálcica aorto-coronaria. Lesión calcificada de hígado, plantea quiste hidatídico antiguo. Adenopatías mediastínicas posiblemente reactivas. Evidente deformidad ósea de la pared torácica derecha, con fracturas consolidación y fusión de arcos costales bajos.